TC DE TÓRAX

HALLAZGOS:
Árbol traqueobronquial principal permeable. Escasas imágenes de impactación mucosa de la vía aérea distal algo mayores en el lóbulo medio y lóbulos superiores. Pequeños nódulos sólidos bilaterales menores de 4 mm, p.ej. en lóbulo superior derecho (imágenes 132 y 135) y en língula (imagen 139 y 164). Opacidad nodular en vidrio esmerilado de 4 mm en el segmento anterior del lóbulo superior izquierdo (imagen 97). No se observan focos de condensación. Bandas atelectásicas en lóbulo medio y língula. Pericardio fino, sin derrame. No se aprecia derrame pleural. Pequeñas hernias de Bochdalek bilaterales. Grandes vasos mediastínicos de calibre y trayecto normales. Linfonodos mediastínicos, hiliares y axilares de tamaño normal. Esqueleto torácico sin lesiones agresivas evidentes. Cambios degenerativos en columna dorsal. Pequeña lesión esclerótica en cuerpo vertebral de T10, con densidad mayor a 1000 UH, que puede corresponder a un foco de enostosis. Secuelas de fracturas consolidadas del 4ª y 5º arco costal anterior derecho. Lesión fusiforme bien definida y con densidad adiposa en el espesor del músculo dorsal ancho a derecha, con las características de una lesión estirpe lipomatosa.

IMPRESIÓN:
Pequeño nódulos sólidos y sub sólidos indeterminados.